TC de tórax

Hallazgos:
Prótesis valvular aórtica biológica. Pequeña imagen lineal en la valva correspondiente al seno no coronariano, 2 mm de grosor, que nace desde el margen de la válvula, que no limitan apertura valvular. No se observan signos de rotura o alteración de la arquitectura de la valva. El área de apertura es de 2,0 cm2. No se observa calcificaciones. Dilatación de aorta ascendente, sin variación al comparar con estudio previo. Restantes segmentos son de calibre normal. Ateromatosis parcialmente calcificada de arco aórtico, aorta torácica y abdominal, con extensión a arteria subclavia izquierda, con placas hipodensas irregulares, especialmente en aorta descendente y abdominal, que no determinan estenosis significativa y sin cambios respecto a estudio previo. Medidas de la aorta: Segmento Medida (mm) Válvula protésica (area de apertura) 2,0 cm2 Porción sinusal 37 x 34 x 40 Unión sino-tubular 37 x 31 Aorta ascendente proximal 46 x 44 Aorta ascendente distal 37 x 35 Arco aórtico transverso 30 x 29 Arco aórtico distal 29 x 27 Istmo 28 x 25 Aorta descendente 32 x 31 Aorta infradiafragmática 27 x 28 Aorta a la altura del tronco celíaco 21 x 23 Aorta a la altura de la arteria mesentérica superior 24 x 26 Aorta a la altura de las arterias renales 21 x 22 Aorta infrarrenal 24 x 24 Tronco de la arteria pulmonar de calibre normal, mide 27 mm de diámetro. Corazón de tamaño normal. Linfonodos mediastínicos de tamaño normal. Superficies pleurales y pericardio sin alteraciones. Árbol traqueo-bronquial principal permeable. Imágenes lineales en segmento apical del LSD asociadas a bronquiolectasias focales, de aspecto cicatricial, sin cambios. No se observa condensación. Tres nódulos en el lóbulo superior derecho, de hasta 5 mm, estables en tamaño. Nódulo poligonal paracisural izquierdo de 4 mm, con el aspecto de linfonodo intrapulmonar. Persiste masa de partes blandas de densidad heterogénea paravertebral derecha, adyacente a los cuerpos vertebrales T6-T7, estable en tamaño. Alambres de esternotomía continuos. Clips quirúrgicos mediastínicos.

Impresión diagnóstica:
Prótesis valvular aórtica protésica, sin signos de estenosis. Pequeña imagen lineal en el margen del seno no coronariano que puede corresponder a pannus. Dilatación de aorta ascendente, sin cambios respecto a estudio previo. Ateromatosis de la aorta, con placas de aspecto vulnerable en aorta descendente. Nódulos pulmonares derechos, de naturaleza indeterminada, estables. Masa paravertebral derecha, estable en tamaño.